Tomografía computada de tórax

Descripción de hallazgos:
Árbol traqueobronquial principal permeable. No se observa foco de condensación ni nódulos sospechosos. Opacidad reticular periférica bilateral asociado a bronquiolectasias por tracción y osificación con patrón dendriforme. No ha aumentado la extensión del compromiso en forma significativa, apreciándose solo un mayor colapso en las zonas de fibrosis. Bulla de 20 mm en el segmento lateral del lóbulo medio. Trazas enfisema centrolobulillar. No se observa derrame pleural. Corazón de tamaño normal. Superficie pericárdica sin alteraciones. Grandes vasos mediastínicos de trayecto y calibre conservados. Placas de ateroma mixtas en la aorta descendente y arco aórtico. No se observa adenopatías mediastínicas. Algunos cambios degenerativos dorsales. En el esqueleto torácico no se observan lesiones óseas destructivas.

Impresión:
Enfermedad pulmonar intersticial difusa con patrón probable UIP, sin progresión significativa con respecto a examen del 2015. Ateromatosis aórtica.